Informe de TC de tórax

Hallazgos:
El nódulo pulmonar del segmento basal antero medial del lóbulo inferior izquierdo no presenta variaciones, mide 25 mm en el eje mayor. La adenopatía mediastínica prevascular no presenta variaciones, mide 18 mm en el eje menor Patrón micronodular de distribución perilinfática en el lóbulo inferior izquierdo, y numerosos nódulos pulmonares bilaterales de distribución al azar, los mayores de aproximadamente 5 mm de diámetro, sin variaciones Aumento de grosor del intersticio axial peribroncovascular y septal en ambos pulmones. Ha aparecido un pequeño foco de atenuación en vidrio esmerilado en el segmento basal lateral del lobulo inferior derecho, cuya naturaleza no es posible precisar. Adenopatías hiliares y mediastínicas bilaterales sin variaciones. Lesión lítica en el manubrio esternal en el arco anterior de la quinta costilla derecha, arco anterior de sexta y séptima costilla izquierda, segundo, octavo y noveno cuerpo vertebral dorsal. Trombosis de la vena subclavia izquierda. Signos de edema en el tejido adiposo de la region axilar izquierda

Impresión:
Nódulo del lóbulo inferior izquierdo de aspecto neoplásico, sin variaciones significativas Enfermedad metastásica sin variaciones. Foco en vidrio esmerilado en el lobulo inferior derecho de naturaleza indeterminada. Trombosis de la vena subclavia.